Hallazgos: Árbol tráqueo-bronquial principal permeable. Grandes vasos mediastínicos de trayecto y calibre normal. Pulmones bien insuflados, sin imágenes de condensación. Opacidades bibasales de aspecto hipoventilatorio. Nódulo de 5 mm en segmento lateral de LM. Nódulo de 3 mm en el segmento medial del lóbulo medio. Nódulo de 4 mm en segmento anterior de LSD No se observa derrame pleural. No se observa linfonodos mediastínicos aumentados de tamaño. Corazón de tamaño normal. Engrosamiento parietal circunferencial a nivel de tercio proximal de esófago, de aproximadamente 3 cm de longitud.
Impresión: Nódulos pulmonares de naturaleza indeterminada. Engrosamiento parietal de esófago proximal.